Informe de TC de tórax

Hallazgos:
Cambios quirúrgicos de lobectomía inferior media derecha. Vía aérea central permeable, pulmones adecuadamente insuflados. Corazón y grandes vasos de calibre normal, no se demostró adenopatías en este estudio no contrastado. No hay derrame pleural ni derrame pericárdico. En esqueleto torácico no se observan lesiones destructivas.

Impresión:
Leve sin evidencia de recidiva, o diseminación torácica.